Tomografía computada de tórax

Descripción de hallazgos:
Se logra adecuado contraste a nivel de arteria pulmonar y ramas segmentarias. No se observa defectos de llene sugerentes de trombos. Arteria pulmonar de calibre normal, con diámetro de 21 mm. Dilatación y defecto de llene en la vena yugular interna derecha. Aorta permeable y de calibre normal. Corazón globalmente aumentado de tamaño con predominio de cámaras izquierdas y desviación del septo hacia la derecha. La relación VD/VI es menor a 1. Derrame pericárdico de leve cuantía, sin cambios significativos. Derrame pleural bilateral de moderada cuantía a derecha y leve a izquierda, sin cambios, de baja densidad. No se observa linfonodos mediastínicos aumentados de tamaño. Árbol tráqueo-bronquial principal permeable. Leve engrosamiento de las paredes bronquiales en forma bilateral, de predominio central, inespecífico. Imagen nodular en el segmento medial del lóbulo medio de 14 mm adyacente a la pleura mediastinal, con centro hipodenso, de menor tamaño que en estudio previo y sin el halo en vidrio esmerilado periférico previamente descrito. Opacidades focales en vidrio esmerilado periféricas en el segmento inferior de la língula. Atelectasias parciales de lóbulos inferiores, de menor tamaño que en estudio previo, especialmente a izquierda. En el espesor de las atelectasia basal derecha se observa algunas áreas hipodensas poco definidas de hasta 26 mm. Glándula tiroides aumentada de tamaño.

Impresión:
Examen sin evidencia de tromboembolismo pulmonar. Nódulo pulmonar del lóbulo medio de menor tamaño, posiblemente corresponda a lesión inflamatoria. Derrame pleural bilateral moderado a derecha y leve a izquierda. Derrame pericárdico leve. Trombosis venosa profunda yugular interna derecha. Áreas hipodensas en el espesor de atelectasia basal derecha. Cardiomegalia. Bocio difuso.